Informe de TC de tórax
Descripción de hallazgos: Vía aérea principal permeable. No se observan imágenes de condensación. Pequeños nódulos pulmonares de hasta 4 mm. (imagen 50, 64, 142, 150). No se observa derrame pleural ni neumotórax. Grandes vasos mediastínicos de trayecto y calibre normales. Corazón de tamaño normal. No se observan linfonodos mediastínicos mayores de 10 mm. Marcadores metálicos en las partes blandas de la región axilar y pared torácica anterior a izquierda.
Impresión: Pequeños nódulos pulmonares de naturaleza indeterminada. /addendum 19-Jun-13 Addendum creado por [NOMBRE] Addendum: Se compara con TC de tórax de febrero de 2013. Los nódulos pulmonares bilaterales descritos actualmente no han variado de tamaño respecto a estudio previo.